INFORME DE TC DE TÓRAX
DESCRIPCIÓN DE HALLAZGOS: Tráquea y bronquios principales permeables, leve engrosamiento difuso de las paredes bronquiales e impactaciones mucosas periféricas. No han aparecido imágenes de condensación ni nódulos de aspecto sospechoso. Enfisema paraseptal y centrolobulillar leve. Superficies pleurales sin alteraciones. No se observa derrame pleural. Corazón de tamaño normal. No hay derrame pericardico. Grandes vasos mediastínicos de calibre y trayecto normales. Placas ateromatosas calcificadas aórticas, coronarias y de troncos supraaórticos, en la aorta descendente de superficie irregular. No se observa linfonodos mediastínicos ni hiliares aumentados de tamaño. Esqueleto torácico sin lesiones infiltrativas evidentes. Secuelas traumáticas costales derechas. Reservorio de quimioterapia posicionado en la región pectoral derecha, con catéter con extremo distal proyectado a la vena cava superior.
IMPRESIÓN DIAGNÓSTICA: Sin evidencias de diseminación torácica de primario conocido. Leve enfisema pulmonar. Ateromatosis aortocoronaria.